Informe de TC de tórax
Hallazgos: Árbol tráqueo-bronquial principal permeable. No se observa focos de condensación. Engrosamiento del intersticio peribroncovascular e interlobulillar bilateral. Tenues densidades parcheadas en vidrio esmerilado en lóbulos superiores. Atelectasias subsegmentarias bibasales. Nódulos paracisurales bilaterales, 6 mm, con aspecto de linfonodos. Derrame pleural bilateral de leve cuantía, algo mayor a derecha. Corazón de tamaño normal. Leve derrame pericárdico. Grandes vasos mediastínicos de trayecto y calibre normales. Linfonodos hiliares bilaterales de hasta 9 mm. Linfonodos retrocrurales derechos de 6 mm.
Impresión diagnóstica: Signos de edema intersticial pulmonar. Derrame pleural bilateral y derrame pericárdico de leve cuantía. Linfonodos hiliares y retrocrurales derechos levemente aumentados de tamaño.